Tomografía computada de tórax

Descripción de hallazgos:
Tráquea y bronquios principales permeables, de calibre normal. Pulmones adecuadamente insuflados. Pequeños focos en vidrio esmerilado de predominio periférico en lóbulo inferior derecho, medio y língula. Opacidades lineales final en ambos lóbulos inferiores de aspecto hipoventilatorio. Atelectasias subsegmentarias bibasales. Sin condensación, nódulos, derrame pleural ni neumotórax. No se observa linfonodos mediastínicos mayores de 10 mm. Corazón de tamaño normal. Sin derrame pericárdico. Calcificaciones en válvula aórtica y mitral Grandes vasos mediastínicos de trayecto y calibre normal. Ateromatosis calcificada en aorta, vasos supraaórticos y coronarios. Esqueleto torácico sin lesiones infiltrativas ni traumáticas evidentes. Edema del tejido adiposo subcutáneo visible.

Impresión:
Pequeños focos de vidrio esmerilado sugerentes de neumonía covid19. Ateromatosis aortocoronaria y de vasos supraaórticos.